Tomografía computada de tórax

Descripción de hallazgos:
Árbol traqueo-bronquial principal permeable. Múltiples nódulos de morfología irregular bilaterales de distribución aleatoria, todos periféricos con predominio en lóbulos inferiores que muestran distintos estadios de cavitación, miden hasta 20 mm de diámetro mayor, en algunos es posible identificar relación entre el nódulo y las ramas subsegmentarias de la arteria pulmonar. No se observa focos de condensación Derrame pleural bilateral de leve cuantía. Corazón de tamaño normal. Leve derrame pericárdico. Grandes vasos mediastínicos de trayecto y calibre normales. No se observan linfonodos mediastínicos aumentados de tamaño. Esqueleto torácico sin lesiones infiltrativas. Catéter yugular derecho con extremo distal en vena cava superior.

Impresión:
Nódulos pulmonares cavitados bilaterales sugerentes de émbolos sépticos. Derrame pleural bilateral de leve cuantía y leve derrame pericárdico.